Tomografía computada de tórax
Antecedentes: Neoplasia renal. Control. Se dispone de tomografía de abril de 2018 para comparar.
Descripción de hallazgos: Persisten los nódulos pulmonares bilaterales sin cambios de tamaño o morfología, el mayor de ellos ubica en el lóbulo superior derecho contactando la superficie pleural, mide 21 mm de diámetro mayor (target). No han aparecido otros nódulos. Superficies pleurales normales. Dilatación de aorta ascendente, mide 43 mm. Placas de ateroma en la pared aórtica. Arteria pulmonar de calibre conservado. Corazón de tamaño normal. Linfonodos hiliares y mediastínicos normales. Estructura ósea sin lesiones destructivas. Prótesis humeral izquierda.
Impresión: Nódulos pulmonares sin cambios.